Informe de TC de tórax
Hallazgos: Adecuado contraste de arteria pulmonar y ramas principales. No se observa defectos de llene sugerentes de trombos. El tronco de la arteria pulmonar mide 26 mm. El corazón presenta una relación ventrículo derecho - ventrículo izquierdo menor a uno. Aumento de tamaño de la aurícula derecha. Calcificaciones en arterias coronarias. Aorta abdominal de calibre conservado, con extensas placas de ateroma parietales parcialmente calcificadas. En el segmento apical de lóbulo superior derecho se observa un nódulo sólido bien definido de 22 x 19 mm, adosado a la pleura mediastínica . Nódulo pulmonar sólido de 5 mm en el segmento ápico-posterior del lóbulo superior izquierdo. Tenues opacidades reticulares e imágenes micronodulares en la periferia del lóbulo medio y lóbulos inferiores, inespecíficas. Vía aérea principal permeable. Linfonodo paratraqueal derecho de 15 mm. Linfonodos subcarinal de 7 mm, paraaórtico de 8 mm, subaórtico de 6 mm y paracardiaco izquierdo de 13 mm. No se observa derrame pleural. Pequeña hernia hiatal por deslizamiento. Imagen lítica en el 6° arco costal izquierdo.
Impresión diagnóstica: Examen sin evidencias de tromboembolismo pulmonar. Nódulo sólido pulmonar derecho de aspecto neoplásico. Adenopatías mediastínicas. Nódulo pulmonar izquierdo de naturaleza indeterminada. Lesión lítica en 6to arco costal izquierdo sugerente de implante secundario. Extensa ateromatosis cálcica aórtica y de arterias coronarias. Leve dilatación de la aurícula derecha.